TC de tórax

Hallazgos:
Estenosis de venas centrales, enfermedad renal crónica en hemodiálisis, catéter hemodiálisis femoral derecho, no se cuenta con tomografías previas. Hallazgos. Vía aérea principal permeable, con engrosamiento difuso de las paredes bronquiales. Enfisema pulmonar paraseptal sustancial y centrolobulillar confluente. Atelectasia de segmento basal posterior del lóbulo inferior izquierdo. Algunas opacidades alveolares nodulares asociadas a engrosamiento septal en la base pulmonar derecha. Nódulos calcificados en los lóbulos superiores, benignos. Nódulo sólido espiculado con retracción de la cisura mayor ubicado en el segmento superior del lóbulo inferior izquierdo, de aproximadamente 16 mm en su eje mayor. Otra lesión nodular sólida peribroncovascular de márgenes algo espiculados, bilobulada, de 20 mm en el segmento basal lateral del lóbulo inferior derecho (190). Leve derrame pleural bilateral mayor a izquierda. Venas yugular interna, subclavia y braquiocefálica izquierda amplias. La vena yugular interna derecha es pequeña, mide 4,2 mm de diámetro, la vena subclavia derecha también está permeable pero disminuida de calibre, mide 5 mm a nivel proximal. Estenosis filiforme en la vena braquiocefálica derecha. La vena cava superior está permeable y de calibre normal. Cayado la vena ácigos amplio. Desarrollo de algunas colaterales venosas pequeñas en la pared torácica derecha. Corazón aumentado de tamaño por dilatación del VI. Aumento de grosor de las paredes del VI. No se observa derrame pericárdico. Calcificaciones en el plano valvular aórtico y en las arterias coronarias. Aorta torácica permeable, tortuosa, con extenso compromiso ateromatoso cálcico y no calcificado difuso, con placas de superficie ulcerada en la porción descendente y un aneurisma sacular del arco, donde el vaso alcanza 50 mm de diámetro. También hay compromiso ateromatoso sin estenosis significativa del origen de los troncos supraaórticos, que se encuentran permeables. Tronco arterial pulmonar permeable, mide 30 mm, las ramas lobares están algo aumentadas de calibre. Hernia hiatal por deslizamiento. No se observaron adenopatías por criterio tamaño. Extremo de catéter en vena cava inferior. Alteración difusa de la densidad ósea compatible con nefropatía crónica. No se observa fracturas.

Impresión:
Extenso enfisema pulmonar. Derrame pleural bilateral mayor a izquierda. Nódulos pulmonares en lóbulos inferiores, de aspecto sospechoso. Cambios fibróticos pulmonares basales derechos. Estenosis crónica acentuada de venas yugular interna, subclavia y braquiocefálica derechas. Extensa enfermedad ateromatosa aortocoronaria, con placas de aspecto vulnerable en aorta descendente y aneurisma sacular del arco aórtico. Dilatación e hipertrofia ventricular izquierda.